TOMOGRAFÍA COMPUTADA DE TÓRAX

HALLAZGOS:
Examen técnicamente adecuado, con buena opacificación de la arteria pulmonar y sus ramas. No se observan defectos de llene en el árbol arterial pulmonar compatibles con trombos. Tronco de la arteria pulmonar de 34 mm de diámetro. Cámaras cardiacas de tamaño conservado, con relación VD/VI < 1. Ateromatosis calcificada en aorta. No se observan linfonodos mediastínicos aumentados de tamaño. Superficies pleurales y pericardio sin alteraciones. Árbol traqueo-bronquial principal permeable. Engrosamiento reticular y panalización en ambas bases pulmonares. Se asocia a engrosamiento intersticial y áreas de relleno alveolar, mayores a izquierda. Derrame pleural bilateral de densidad líquida, mínimo a derecha y moderado a izquierda, determinan atelectasias pasivas basales de los lóbulos inferiores. Esqueleto torácico sin lesiones. Cambios degenerativos de columna vertebral. Fractura en cuña del cuerpo vertebral T6. Secuela de fracturas costales en la tercera costilla derecha y tercera, cuarta, quinta costillas izquierdas.

IMPRESIÓN:
Examen sin evidencias de tromboembolismo pulmonar. Dilatación del tronco arteria pulmonar. Enfermedad pulmonar intersticial difusa asociado a áreas de relleno alveolar que podría estar en contexto inflamatorio-infeccioso. Derrame pleural bilateral, moderado izquierda y mínimo a derecha. Ateromatosis aórtica. Fractura en cuña del cuerpo vertebral T6. Secuelas de fracturas costales.